Tomografía computada de tórax

Descripción de hallazgos:
Se logra adecuado contraste a nivel de arteria pulmonar y ramas segmentarias. No se observan defectos de llene sugerentes de trombos. Arteria pulmonar a nivel de la bifurcación de calibre normal. Mide 2,6 cm. Cámaras cardiacas de tamaño normal, sin desviación de septo y con relación VD/VI menor a 1. Leve derrame pericárdico. Árbol tráqueo-bronquial principal permeable. Grandes vasos mediastínicos de trayecto y calibre normal. Pulmones bien insuflados, condensación del segmento medial del lóbulo medio asociado a fenómenos de atelectasia. Pequeño nódulo sólido de 4 mm, en el segmento lateral del lóbulo medio, de aspecto indeterminado. Leve derrame pleural derecho. No se observa linfonodos mediastínicos aumentados de tamaño.

Impresión:
Examen negativo para tromboembolismo pulmonar. Condensación del segmento medial del lóbulo medio, asociado a fenómenos atelectásicos, que pueden corresponder a una neumonía. Leve derrame pleural derecho. Leve derrame pericárdico. Pequeño nódulo pulmonar de aspecto indeterminado.